Hallazgos: Suturas metálicas de esternotomía. Catéter de hemodiálisis ingresando por la región supraclavicular izquierda, con extremo distal en la aurícula derecha. Catéter venoso central izquierdo con extremo distal en vena cava superior. Trombosis parcial de venas yugulares internas y vena braquiocefálica izquierda. Defecto de llene en rama arterial segmentaria anterior del LSD, compatible con trombo. Tronco de la arteria pulmonar de 27 mm de diámetro. Relación VD/VI menor a 1. Ambos valores en rango normal. Corazón aumentado de tamaño. Prótesis valvular aórtica.. Derrame pericárdico leve. Linfonodos mediastínicos de tamaño conservado. Sonda enteral visualizada hasta el duodeno Leve neumotórax izquierdo. Tubo de drenaje pleural izquierdo con su extremo distal a nivel del espacio pleural posterior del tercio inferior del hemitórax. Leve derrame pleural derecho. Árbol traqueo-bronquial principal permeable. Extensas opacidades en vidrio esmerilado y engrosamiento intralobulillar difuso. No se observa evidente engrosamiento del intersticio axial en este control. Esqueleto torácico sin alteraciones.
Impresión: Extensas opacidades en vidrio esmerilado bilateral que sugieren edema no cardiogénico. Trombosis venosa de yugulares internas y vena braquiocefálica izquierda. Mínimo neumotórax izquierdo. Leve derrame derecho. Cardiomegalia y derrame pericárdico.